Hallazgos:
Arbol traqueobronquial permeable, se encuenta ocupado en su tercio proximal por tubo endotraqueal con extremo previo a la bifurcación carinal. Esófago presenta en su lumen una sonda nasoenteral con extremo distal ubicado en antro gástrico. Vías venosas centrales ingresando por ambas venas subclavias y con extremo distal ubicado a nivel de aurícula derecha. Se observan linfonodos aumentados de tamaño a nivel de espacio prevascular y pretraqueal, alcanzando hasta 2 cm de diámetro máximo, algunos de ellos se observan calcificados a nivel infracarinal. Estructuras vasculares mediastínicas de configuración habitual, destaca el diámetro aumentado del tronco de la arteria pulmonar que alcanza hasta 3.3 cm. Pulmones adecuadamente expandidos, presentan numerosos focos de condensación y nódulos, algunos con signos de cavitación. Existe leve cantidad de derrame pleural en forma bilateral. No observo signos de neumotórax.

Impresión:
Múltiples focos de condensación bilaterales que pueden estar en el contexto de una vasculitis , sin poder descartar proceso infeccioso asociado Dilatación del tronco y de las ramas principales de arteria pulmonar, que puede traducir hipertensión pulmonar. Derrame pleural bilateral.